Tomografía computada de tórax

Descripción de hallazgos:
Tubo endotraqueal en posición adecuada. Línea venosa en vena cava superior. Arbol tráqueo bronquial principal permeable. Focos de condensación en los lóbulos inferiores. En el lóbulo medio y língula se observa focos de condensación de menor tamaño y distribución periférica. También se observa algunos focos de condensación pequeños de distribución peribroncovascular en el lóbulo medio, língula y lóbulo inferior izquierdo. En ambos pulmones se observa también algunas áreas de zonas de atenuación en vidrio esmerilado. No se observa imágenes sugerentes de excavación en relación a lo focos de condensación. No se observa derrame pleural. Cámaras cardíacas de tamaño normal. Sonda enteral avanzada hasta abdomen.

Impresión:
Enfermedad pulmonar multifocal con patrón de relleno alveolar. Las imágenes son compatibles con neumonía bacteriana multifocal, sin embargo la distribución periférica y peribroncovascular en algunos segmentos hacen plantear la posibilidad de una neumonía organizada.